Tomografía computada de tórax

Hallazgos:
Árbol traqueo-bronquial principal permeable. Pulmones adecuadamente insuflados, sin imágenes de condensación. Pequeños nódulos de 1 y 2 mm en la periferia del lóbulo superior derecho (imagen 96). No se observan nódulos sospechosos mayores 3 mm. No se observa derrame pleural Corazón de tamaño normal. No se identifica derrame pericárdico Grandes vasos mediastínicos de trayecto y calibre normales. Ateromatosis aórtica No se observan linfonodos mediastínicos aumentados de tamaño. Esqueleto torácico sin lesiones traumáticas ni destructivas. Leves cambios degenerativos en columna dorsal. Pequeña hernia hiatal

Impresión diagnóstica:
Pequeños nódulos en la periferia del lóbulo superior derecho, inespecíficos. Ateromatosis aórtica. Pequeña hernia hiatal.